Antecedentes clínicos esclerodermia. Hallazgos. Tráquea y bronquios de calibre normal, permeables. No se identifica enfermedad pulmonar intersticial ni áreas de condensación. Granulomas calcificados bilaterales de hasta 3 mm residuales. Atelectasia segmentaria lingular y en lóbulo medio. No hay evidencias de derrame pleural. Corazón de tamaño normal. Arteria pulmonar de calibre conservado. Aorta de calibre normal. Arteria subclavia derecha aberrante de trayecto retroesofágica como variante de la normalidad. Tronco vasculares supraaórticos de calibre normales. Timo con moderada involución adiposa. No se identifican lesiones óseas destructivas. Diminución difusa del coeficiente de atenuación hepático.
Impresión: Examen sin evidencia de compromiso pulmonar por su enfermedad base. Leve esteatosis hepática difusa.